TC de tórax

Hallazgos:
Árbol traqueo-bronquial principal permeable con secreciones en tráquea y bronquio fuente derecho. Intersticio engrosado, opacidades en vidrio esmerilado en ambos lóbulos inferiores. Atelectasias subsegmentarias bilaterales en lóbulos superiores e inferiores. No se observan nódulos mayores a 4mm. Leve derrame pleural bilateral. Pericardio sin alteraciones. Corazón severamente aumentado de tamaño, con dilatación de sus cuatro cavidades. Dilatación de la aorta ascendente de 42mm de diámetro. Aumento del calibre del tronco de la arteria pulmonar de 46mm. Adenopatía paratraqueal interior derecha de 11mm. Nódulo tiroídeo izquierdo hipodenso de 12mm Fracturas antiguas costales izquierda.

Impresión:
Signos de hipertensión pulmonar. Signos de edema pulmonar, asociado a leve derrame pleural bilateral. Severa cardiomegalia. Dilatación aneurismática de la aorta ascendente. Adenopatía paratraqueal inferior derecha. Nódulo tiroídeo izquierdo.